Informe de TC de tórax
Hallazgos: Se logra adecuado contraste a nivel de arteria pulmonar y ramas segmentarias. Dilatación severa del tronco de la arteria pulmonar, el que presenta un diámetro aproximado de 63 mm, y dilatación de las ramas arteriales principales. Se identifican defectos de llene periféricos que producen ángulos obtusos con el lumen de las arterias, algunos con calcificaciones, hallazgo más evidente en las ramas principales de la arteria pulmonar, compatibles con trombos parcialmente recanalizados. Oclusión de la rama para el segmento medial del lóbulo medio. Aumento del calibre de las arterias bronquiales. Resto de grandes vasos mediastínicos de trayecto y calibre normales. Placas de ateroma aórticas, con calcificaciones. No hay hipertrofia de arterias bronquiales. Aumento del tamaño cardiaco a expensas del crecimiento de las cavidades derechas, con incurvación paradojal del de septo IV y con relación VD/VI mayor a 1. Engrosamiento de la pared del ventrículo derecho. Árbol tráqueo-bronquial principal permeable. Pulmones bien insuflados, sin imágenes de condensación ni nódulos, opacidad pulmonar inhomogenea con patrón en mosaico. Nodulo de 5 mm LID (img 115). No se observa derrame pleural ni pericárdico. No se observa linfonodos mediastínicos aumentados de tamaño. Pequeña hernia hiatal por deslizamiento. Clips quirúrgicos en lecho vesicular.
Impresión diagnóstica: Signos de hipertensión pulmonar severa, engrosamiento parietal y material organizado en ramas pulmonares principales, con algunas estenosis perifericas, plantea TEP crónico como primera posibilidad, menos probable HTP con ateromatosis avanzada y trombo organizado in situ. Cardiomegalia con aumento de las cavidades derechas. Ateromatosis aórtica. Hernia hiatal.